TC de tórax

Hallazgos:
Examen con buena opacificación de la arteria pulmonar y sus ramas. Con artefactos de movimiento respiratorio. No se observan defectos de llene en el árbol arterial pulmonar compatibles con trombos. Tronco de la arteria pulmonar de 24 mm de diámetro. Corazón aumentado de tamaño, con relación VD/VI < 1. Ateromatosis aórtica, de vasos supraaórticos y coronarios. Persiste el contenido hipodenso en la vena cava superior que se extiende hacía la aurícula derecha. Signos de trombosis crónica de la vena yugular interna derecha. Resto de los vasos mediastínicos de trayecto y calibre conservados. No se observan linfonodos mediastínicos aumentados de tamaño. Pericardio sin alteraciones. Derrame pleural laminar bilateral. Árbol traqueo-bronquial principal permeable. No se observan imágenes de condensación. Finas bandas atelectasicas subsegmentarias en LM, Lingula y en segmentos basales posteriores Fracturas costales en la 4°,5° y 6° costillas derechas cercanas a unión costocondral. Resto del examen sin cambios.

Impresión:
Examen sin evidencias de tromboembolismo pulmonar. Fracturas costales derechas. Derrame pleural laminar bilateral. Persiste trombo en vena cava superior, con extensión hacia aurícula derecha. Trombosis venosa crónica de la vena yugular interna derecha.